Hallazgos:
Tráquea y bronquios fuentes permeables. Bronquiectasias cilíndricas y varicosas de distribución difusa bilaterales asociadas a engrosamiento de las paredes bronquiales y fenómenos de impactación mucosa. Disminución de volumen y opacidades de relleno alveolar del segmento posterior y apical del lóbulo superior derecho, sin variaciones significativas. Pequeño foco de condensación en el segmento basal anteromedial del lóbulo inferior izquierdo, sin cambios. Densidades nodulares centrollobulillares pulmonares bilaterales, por impactación mucosa de la vía aérea. No se observa derrame pleural ni neumotórax. Grandes vasos mediastínicos de calibre conservado. Corazón de tamaño normal. Linfonodos mediastínicos de tamaño normal.

Impresión:
Bronquiectasias multisegmentarias bilaterales asociados a signos inflamatorios de la vía aérea, sin cambios significativos respecto a examen previo. Atelectasia parcial del lóbulo superior derecho y pequeño foco de condensación del lóbulo inferior izquierdo sin cambios.